Descripción de hallazgos:
Árbol traqueo-bronquial principal permeable. Extensa condensación del segmento apicoposterior y língula del LSI, con algunas áreas hipodensas con bronquiectasias quísticas en su interior, principalmente en segmento apicoposterior. Se observan además otros 2 focos de condensación en el segmento anterior del LSD y en el segmento superior del LII. Esta última tiene una cavitación de 15 mm y algunas bronquiectasias asociadas. Múltiples imágenes nodulares centrolobulillares, con distribución de árbol en brote en ambos campos pulmonares, de predominio a izquierda. Algunos nódulos están cavitados. Leve derrame pleural izquierdo adyacente a los focos de condensación izquierdos. Corazón de tamaño normal y pericardio sin alteraciones. Calcificación de arterias coronarias. Grandes vasos mediastínicos de trayecto y calibre normales. Se observan linfonodos cervicales inferiores, mediastínicos e hiliares, menores de 10 mm. Esqueleto torácico sin lesiones traumáticas ni infiltrativas evidentes.

Impresión diagnóstica:
Extensa condensación en LSI necrotizante y otros dos focos en el LII y LSD cavitadas bilaterales, mayor a izquierda, asociadas a extensos signos de bronquiolitis infecciosa, hallazgos compatibles con diagnostico de referencia. Derrame pleural izquierdo leve. Calcificación de arterias coronarias.